TC DE TÓRAX

DESCRIPCIÓN DE HALLAZGOS:
Árbol traqueo bronquial principal de calibre normal y permeable. Aumento de grosor difuso de las paredes de bronquios segmentarios y subsegmentarios. Enfisema centro lobulillar bilateral de predominio en lóbulos superiores. Abundantes densidades centrolobulillares en “arbol en brote” en el lóbulo medio, donde se observa además una banda densa que puede corresponder a atelectasia subsegmentaria o lesión cicatricial. No se observa derrame pleural ni neumotórax. Aorta torácica, arteria pulmonar y troncos arteriales supra aórticos de calibre normales. Pequeñas calcificaciones en relación al arco aórtico y el origen del tronco braquiocefálico. Corazón de tamaño normal sin derrame pericárdico. No se identifican linfonodos mediastínicos aumentados de tamaño.

IMPRESIÓN:
Enfisema centro lobulillar. Imágenes compatibles con bronquiolitis infecciosa en el lóbulo medio. Ateromatosis cálcica aórtica.